TC DE TÓRAX

HALLAZGOS:
Se explora el territorio arteria pulmonar y arterias principales bifurcación, arterias lobares segmentarias y subsegmentarias. Extensos defectos de llene tromboembólicos que comprometen ambas arterias pulmonares y bifurcaciones lobares, segmentarias y subsegmentarias para ambos lóbulos superiores e inferiores y lóbulo medio, de aspecto reciente. Corazón de tamaño normal. La relación VD - VI es menor de 1. Tráquea y bronquios de calibre normal, permeable. Banda atelectásica subsegmentaria en ambos lóbulos inferiores, mayor a izquierda. Arteria pulmonar de calibre normal con índice de aortopulmonar normal. Aorta de calibre y trayecto normales. Vena cava superior y troncos vasculares supraaórticos de calibres conservados. No se identifican adenopatías mediastínicas ni axilares. Pared torácica sin lesiones. No se identifican lesiones óseas.

IMPRESIÓN:
Tromboembolismo pulmonar agudo, con extenso compromiso de arterias pulmonares, lobares y segmentarias. No se observan signos indirectos sobrecarga de cavidades derechas. Atelectasia subsegmentaria ambos lóbulos inferiores, mayor a izquierda.